Informe de TC de tórax
Descripción de hallazgos: Se observa opacidades reticulares intralobulillares y áreas de atenuación en vidrio esmerilado en ambos campos pulmonares, con discreto predominio de compromiso en la periferia, sin distribución preferente en el eje cráneocaudal. No se observa panalización u otros elementos categóricos de fibrosis pulmonar. En el segmento superior del lóbulo inferior derecho se identifica un nódulo de 6 mm de diámetro. En el segmento lateral del lóbulo medio se identifica un nódulo periférico de 3 mm de diámetro. Las estructuras vasculares mediastínicas no presentan alteraciones, salvo algunas placas calcificadas en las paredes aórticas. No se observa linfonodos mediastínicos aumentados de tamaño.
Impresión: Enfermedad pulmonar difusa sin elementos categóricos de fibrosis. Su aspecto es inespecífico puede corresponder a manifestación de la toxicidad de droga. Pequeños nódulos pulmonares de naturaleza indeterminada.